Descripción de hallazgos:
Artefacto de movimiento respiratorio y cardíaco, que degrada la calidad del estudio. Adecuado contraste de arteria pulmonar y ramas principales. Dilatación y defecto de llene central en rama para el segmento basal lateral del lóbulo inferior derecho, con extensión a rama subsegmentaria, compatible con trombo. Tronco de la arteria pulmonar de calibre normal, mide aproximadamente 24 mm. Corazón de tamaño conservado, con una relación de VD-VI menor de 1. Aorta de calibre normal, con algunas placas de ateroma parietales parcialmente calcificadas. Linfonodos mediastínicos de tamaño normal. Vía aérea principal permeable. No se observa focos de condensación ni nódulos pulmonares sospechosos. Atelectasias bibasales y en segmento ápico - posterior del lóbulo superior izquierdo. Tenue patrón de atenuación en mosaico pulmonar bilateral, con menor número de estructuras vasculares en las áreas hipodensas, inespecífico. No se observa derrame pleural. Esqueleto torácico sin lesiones destructivas.

Impresión:
Tromboembolismo pulmonar segmentario y subsegmentario basal derecho de aspecto agudo sin signos de sobrecarga ventricular. Ateromatosis aórtica leve.